TC de tórax

Descripción de hallazgos:
Se obtiene una adecuada opacificación de grandes vasos mediastínicos. En la aorta descendente a 4 cm de la emergencia de la arteria subclavia izquierda se observa una dilatación fusiforme hacia distal que alcanza un diámetro máximo de hasta 4,4 cm. A 8,8 cm desde la emergencia de la arteria subclavia se observa imagen hipodensa irregular que tiene un espesor m{aximo de 9 mm y se extiende por 4,7 cm que puede corresponder a una placa blanda de ateroma o trombo intraluminal. Tronco de la arteria pulmonar de calibre normal (2.3 cm). No se observan adenopatías mediastínicas mayores a 10 mm. Se observan diez nódulos pulmonares de aspecto indeterminado, a derecha: un nódulo de 4 mm en segmento apical del lóbulo superior, un nódulo 3 mm en el segmento medial del lóbulo medio, dos nódulos de 6 mm en el segmento basal anterior del lóbulo inferior. A izquierda, un nódulo de 3 mm en el segmento anterior del lóbulo superior derecho, un nódulo de 5 mm en el segmento inferior de la língula, 3 nódulos de 2, 3 y 7 mm en el segmento basal anteromedial y uno de 2 mm en el segmento basal lateral del lóbulo inferior izquierdo. Se observa una pequeña bula de 6.5 mm en el segmento ápico posterior del lóbulo superior izquierdo. Corazón de tamaño normal. No se observa derrame pericárdico ni derrame pleural.

Impresión:
Dilatación fusiforme de aorta descendente. Nódulos pulmonares de aspecto indeterminado.